Tomografía computada de tórax

Hallazgos:
Tráquea y bronquios principales permeables. Estructuras vasculares mediastínicas de trayecto y calibre normales. No se observa linfonodos mediastínicos aumentados de tamaño. Corazón de tamaño normal. Pericardio fino. Superficie pleural lisa. No se observan nódulos pulmonares sospechosos. Foco de necrosis grasa en cuadrante inferior de la mama derecha.

Impresión diagnóstica:
Sin evidencia de ese diseminación intratorácica.